Informe de TC de tórax

Descripción de hallazgos:
Árbol traqueo-bronquial principal permeable. No han aparecido nódulos pulmonares. No se identifican focos de condensación. Trazas de enfisema centrolobulillar. Superficies pleurales y pericárdica sin alteraciones. No se observa linfonodos mediastínicos mayores a 10 mm, linfonodo subaórtico sin cambios. Corazón de tamaño normal. Grandes vasos mediastínicos de calibre y trayecto conservado. Ateromatosis aortocoronaria. Persisten las lesiones óseas líticas en cuerpos vertebrales dorsales, esternón, costales y humerales, sin cambios significativos. Fractura del séptimo arco costal derecho conocida, consolidada.

Impresión diagnóstica:
Examen sin cambios significativos.